Tomografía computada de tórax
Hallazgos: Árbol traqueo-bronquial principal permeable. Opacidades en vidrio esmerilado de predominio periféricas, bilaterales, que comprometen todos los lóbulos. Se asocia a focos de condensación en el segmento posterior del LSD, en el segmento ápico posterior del LSI y en las regiones posteriores de ambos lóbulos inferiores. Superficies pleurales y pericardio sin alteraciones. El tronco de la arteria pulmonar mide 20 mm de diámetro. Adenopatía subcarinal de 10 mm. Esqueleto torácico sin lesiones. En las porciones visibles de abdomen se observa esteatosis hepática difusa.
Impresión diagnóstica: Signos de neumonía multifocal bilateral, con características concordantes con neumopatía COVID 19. Adenopatía subcarinal, inespecífica. Esteatosis hepática difusa.